Descripción de hallazgos: Examen técnicamente adecuado, con buena opacificación de la arteria pulmonar y sus ramas. No se observan defectos de llene en el árbol arterial pulmonar compatibles con trombos. Algunas de las ramas de los segmentos basales posteriores derechos de menor calibre en relación a la masa de dicho lóbulo, y que en examen actual impresiona de mayor tamaño con respecto estudio previo, mide aproximadamente 45 mm de diámetro (previamente 36 mm). También han aumentado de tamaño los nódulos pulmonares asociados a la masa principal, lo que alcanza actualmente de 16 mm. Tronco de la arteria pulmonar de 24 mm de diámetro. Cámaras cardiacas de tamaño conservado, con relación VD/VI < 1. Grandes vasos mediastínicos sin alteraciones. Adenopatías paracardíacas derechas y linfonodos hiliares derechos de similar tamaño, miden hasta 10 mm. Superficies pleurales y pericardio sin alteraciones. Árbol traqueo-bronquial principal permeable. Cambios postquirúrgicos en el pulmón derecho, no se observando imágenes de condensación. Esqueleto torácico sin lesiones infiltrativas evidentes. Reservorio de quimioterapia pectoral derecho con catéter cuyo extremo distal se ubica en vena cava superior.
Impresión diagnóstica: Examen sin evidencias de tromboembolismo pulmonar. Masa pulmonar derecha asociada a nódulos satélites, de mayor tamaño que en estudio previo. Adenopatías mediastínicas e hiliares pulmonares derechas de similar tamaño. Resto del estudio sin cambios significativos.